Tomografía computada de tórax
Descripción de hallazgos: Adecuado realce en el tronco y las ramas de la arteria pulmonar que se muestran permeables, sin evidencia de tromboembolismo. Dilatación del tronco de arteria pulmonar hasta 38 mm. Cambios postquirúrgicos de recambio valvular mitral, sutura de alambre del esternón con elementos continuos, sin colecciones retroesternales. Irregularidad de la pared de ambas aurículas, ausencia de flujo en orejuela izquierda. Prótesis normosituada en posición mitral. Calcificación severa del anillo valvular. Aorta torácica con placas parcialmente calcificadas en aorta ascendente, arco y aorta descendente, además de los troncos supraaórticos que se muestra permeables. Drenaje venoso pulmonar sin alteraciones. Derrame pericárdico de moderada cuantía con realce de las hojas del pericardio y pequeñas burbujas de gas a nivel del bolsillo anterior, en cuyo espesor se reconoce electrodos de monitoreo epipericárdicos. Derrame pleural bilateral de moderada cuantía, sin realce de la hojas pleurales. Tráquea y bronquios principales permeables, atelectasia pasiva de segmentos basales ambos lóbulos inferiores. Atelectasia subsegmentarias en ambos lóbulos superiores. En las imágenes de abdomen superior se observa leve ascitis periesplénica.
Impresión diagnóstica: Examen negativo para tromboembolismo pulmonar. Signos de hipertensión pulmonar. Derrame pericárdico, con cambios inflamatorios especialmente hacia anterior. Significativo derrame pleural bilateral, atelectasia pasiva de lóbulos inferiores.